TC de tórax

Hallazgos:
La aorta ascendente tiene un calibre de 3,1 cm. El arco aórtico presenta origen convencional de los troncos supra aórticos que se ven permeables, hay una dilatación significativa de la aorta a nivel del istmo, que alcanza un calibre máximo de 6 cm., y se extiende en una longitud aproximadamente 6,4 cm . Presenta un extenso trombo mural, que ocupa aproximadamente un 50% del lúmen, el cual tiene algunas calcificaciones en y su espesor. La aorta descendente en el tercio proximal y medio tiene un calibre de aproximadamente 2,4 cm, con moderada ateromatosis parietal, es marcadamente tortuosa, con un área de acodamiento y estenosis en el tercio distal (lumen de 10 mm), posterior a esta área hay una dilatación post estenótica donde alcanza 30 mm. En la unión toráco abdominal y aorta abdominal son de calibre normal, tronco celiaco, arteria mesentérica superior y ambas renales permeables y de buen calibre. Corazón de tamaño normal. No hay derrame pleural ni peri cárdico. Tráquea y bronquios centrales permeables. Nódulo subpleural en relación a cisura mayor derecha , de 3 mm. No observo alteraciones del esófago torácico. Los cortes abdominales muestran una lesión hipodensa hepática sugerente de un quiste simple, y una lesión de aspecto quística de la cola del páncreas de 10 mm. Nódulo hipodenso de la glándula supra renal izquierda de aproximadamente 10 mm.

Impresión diagnóstica:
Aneurisma del istmo aórtico, con trombo mural asociado. Moderada ateromatosis aórtica. Hay un área de estenosis relativa de la aorta descendente distal por “acodadura”. Quiste de la cola del páncreas. Pequeño nódulo de la supra renal izquierda sugerente de adenoma. Quiste hepático.